Informe de TC de tórax

Descripción de hallazgos:
Examen limitado por artefacto de movimiento respiratorio. Arbol tráqueo bronquial principal permeable. Atelectasia pasiva completa del lóbulo inferior izquierdo. Engrosamiento del intersticio peri-broncovascular, y de los planos cisurales, que puede estar en el contexto de algún grado de edema intersticial. Foco periférico de condensación comprometiendo la porción más medial de los segmentos anterior del lóbulo superior y lingular superior del pulmón izquierdo. Derrame pleural bilateral de moderada cuantía, mayor a izquierda, la densidad es similar a la del agua, no se logra determinar presencia de tabiques ni engrosamiento pleural dado que se trata de un estudio no contrastado. En el mediastino se observa múltiples linfonodos algunos aumentados de tamaño en ubicación paratraqueal superior e inferior y subcarinal. Aorta con extensa calcificaciones, puentes aorto-coronarios. Corazón de tamaño global conservado. Anillo radioopaco a nivel de la válvula mitral. Electrodos de estimulación epicárdica ingresando borde inferior. Esternotomía fijada con cerclaje de alambre, no observo presencia de gas en su vecindad. No observo neumotórax.

Impresión diagnóstica:
Moderado derrame pleural bilateral mayor a izquierda. Signos de edema pulmonar intersticial. Foco pequeño de condensación periférico medial a izquierda.